TC DE TÓRAX

HALLAZGOS:
No se cuenta con TAC de torax previo para comparar. Árbol tráqueo-bronquial principal permeable. Grandes vasos mediastínicos de trayecto y calibre normal. No se observa nódulos pulmonares sospechosos.. Banda de aspecto residual en el segmento basal anterior del LID. No se observa derrame pleural. No se observa linfonodos mediastínicos aumentados de tamaño. Corazón de tamaño normal.

IMPRESIÓN DIAGNÓSTICA:
Sin evidencias de diseminación macroscópica de su enfermedad de base.